Hallazgos: Persiste el derrame pleural derecho de leve menor cuantía, asociado a un engrosamiento pleural y focos de mayor densidad posiblemente material de pleurodesis. Bandas densas atelectásicas en el lóbulo inferior derecho. Ha aparecido pequeño derrame pleural izquierdo. Placas pleurales calcificadas sin cambios. Han aumentado de tamaño algunos linfonodos en las cadenas paratraqueal superior derecha, subcarinal y paraaórtico. Corazón de tamaño conservado. Grandes vasos mediastínicos de trayecto y calibre conservado. Existen pequeñas placas ateromatosas a nivel del cayado aórtico y a nivel de las arterias coronarias, algunas calcificadas. Enfisema paraseptal y centrolobulillar sin cambios. No se identifican lesiones óseas destructivas en estas proyecciones. Catéter venoso de quimioterapia subclavio izquierdo con su extremo distal a nivel de la vena cava superior.
Impresión: Pleurodesis a derecha. Derrame pleural bilateral leve bilateral. Placas pleurales calcificadas, posiblemente por exposición a Asbesto. Discreto aumento de tamaño de linfonodos mediastínicos.